Descripción de hallazgos: Tráquea y bronquios permeables. Leve engrosamiento bronquial en los lóbulos inferiores. Bandas atelectásicas subsegmentarias basales bilaterales. No se observan focos de condensación ni nódulos pulmonares sospechosos. Enfisema pulmonar de predominio centrolobulillar. Derrame pleural laminar izquierdo. Engrosamiento pleural de aspecto nodular de 34 x 0,9 cm en la región posterior del hemitórax izquierdo en relación al lóbulo inferior. Grandes vasos mediastínicos de trayecto normal. Aumento de calibre del tronco de la arteria pulmonar, mide 34 mm. No se observan evidentes defectos de llene. Corazón con aumento de tamaño de las cavidades derechas. Pericardio sin alteraciones. Linfonodo paraaórtico izquierdo aumentado de tamaño, mide 11 mm de diámetro. Linfonodo infraclavicular izquierdo aumentado de tamaño, mide 11 mm. En la pared torácica se observa una masa de partes blandas que compromete la región lateral de la tercera costilla izquierda, expansiva, que mide 4,5 x 3,5 cm. Se asocia a un engrosamiento pleural en la región anterior. Incidentalmente, se observa una asimetría de la región subglótica a la altura del cartílago cricoides con engrosamiento nodular de éste a derecha donde alcanza 11 mm. Imagen de partes blandas que ocupa principalmente la región medular de la cabeza humeral izquierda y pérdida de definición de la región superior de la espina de la escápula a derecha.
Impresión: Derrame pleural laminar izquierdo. Bandas atelectásicas basales bilaterales. Masa de partes blandas en hemitórax izquierdo y engrosamientos pleurales que impresionan relacionado con su enfermedad de base (plasmocitoma). Aumento de calibre del tronco de la arteria pulmonar y signos de sobrecarga a derecha. Engrosamiento nodular en la región subglótica derecha. Adenopatía infraclavicular izquierda y paraaórtica